TC de tórax

Descripción de hallazgos:
Tráquea y bronquios principales permeables. Atelectasia cicatricial, con bronquiectasias por tracción de segmentos apical y anterior del lóbulo superior derecho. No hay foco de condensación. Nódulos pulmonares que no han variado respecto a estudio previo. Leve enfisema pulmonar. Moderado derrame pleural bilateral, sin realce de las hojas pleurales. Atelectasia pasiva de los segmentos basales de lóbulos inferiores. No hay adenopatías mediastínicas, ateroma con placas parcialmente calcificadas de pared irregular del arco aórtico y segmento descendente de la aorta torácica. Corazón aumentado de tamaño, dilatación de aurícula izquierda. Calcificación severa de la válvula mitral, la fibrosa mitroaórtica y calcificación leve de velos aórticos. Moderada calcificación coronaria. Vía venosa derecha ingresando por yugular con extremo distal en vena cava superior. Sonda enteral por esófago torácico con extremo distal a nivel gástrico.

Impresión diagnóstica:
Ateromatosis aortocoronaria. Calcificación mitral y aórtica. Moderado derrame pleural, atelectasia pasiva asociada. Leve enfisema, nódulos pulmonares sin cambios.